Tomografía computada de tórax

Hallazgos:
Vía aérea principal permeable. Traqueostomía bien posicionada. Ascenso del hemidiafragma derecho. No se observa focos de condensación ni nódulos de morfología sospechosa. No se observa derrame pleural. Grandes vasos mediastínicos permeables y de calibre conservado. Persiste imagen lineal hiperdensa en el lumen de la vena yugular interna derecha. Corazón de tamaño normal. Extensas calcificaciones en arterias coronarias. No se observa derrame pericárdico. En el mediastino prevascular izquierdo, adyacente al arco aórtico y el origen de los troncos supraaórticos se observa leve cantidad líquido hiperdenso (47 UH), sin paredes delimitadas ni neumomediastino, que no estaba presente en tomografía previa. Sonda enteral avanzada a abdomen. No se observa adenopatías hiliares ni mediastínicas. Catéter yugular izquierdo con extremo distal en vena cava superior y catéter epicutáneo izquierdo con extremo en vena innominada. Alteración difusa la densidad ósea, posiblemente en contexto de nefropatía crónica. Fractura del cuerpo vertebral lumbar y fractura levemente desplazada de la apófisis espinosa de T1, de aspecto no reciente. Aumento de la densidad y moderada cantidad líquido las partes blandas de la región lumbar derecha.

Impresión diagnóstica:
Líquido mediastínico prevascular izquierdo de aspecto hemático. No se observaron colecciones mediastínicas. Ateromatosis coronaria. Imagen sugerente de fragmento de catéter en el lumen de la vena yugular interna derecha. Ascenso diafragmático derecho. Resto sin variaciones significativas.